TC de tórax

Antecedentes clínicos:
Estudio preoperatorio, reintervención prótesis valvular aórtica, recambio valvular, endocarditis infecciosa.

Hallazgos:
Vía aérea principal permeable. No se observa focos de condensación ni nódulos pulmonares sospechosos. No se identifica derrame pleural. Aumento de calibre del tronco arteria pulmonar hasta 32 mm. Prótesis valvular aórtica - raíz aórtica y prótesis mitral. Calcificaciones parietales aórticas. Corazón aumentado de tamaño. No se observa derrame pericárdico ni colecciones mediastínicas. Calcificaciones coronarias. Algunos linfonodos mediastínicos de hasta 11 mm. Esternotomía, con alambres bien alineados, continuos y discreto aumento de densidad de las partes blandas adyacentes. No se observa lesiones óseas infiltrativas.

Impresión:
Aumento de calibre del tronco arteria pulmonar. Ateromatosis aortocoronaria. Pequeñas adenopatías mediastínicas.